Descripción de hallazgos:
Cáncer de colon etapa IV quimioterapia, se compara con examen del febrero de 2019. Hallazgos. Tráquea y bronquios principales permeables. Engrosamiento de las paredes bronquiales difuso y algunas dilataciones cilíndricas en la vía aérea periférica. Persisten sin cambios las opacidades centrolobulillares periféricas del pulmón derecho. Han disminuido significativamente los focos de relleno alveolar y densidades centrolobulillares de língula y lóbulo inferior izquierdo. Patrón de atenuación en mosaico pulmonar bilateral, con menor calibre de los vasos renales de menor densidad. Ha aumentado de tamaño un nódulo sólido del segmento posterior del lóbulo superior derecho, de 3 a 5 mm (imagen 88) y se ha hecho evidente otro en segmento superior del lóbulo inferior derecho, de 3 mm (105). No se observa derrame pleural. Grandes vasos del mediastino de calibre normal y permeables. Calcificaciones parietales en aorta y troncos supraaórticos. Corazón de tamaño normal. Calcificaciones coronarias. No se observa derrame pericárdico. Reservorio en tejido subcutáneo pectoral derecho, con extremo de catéter insinuado en la aurícula derecha. Adenopatía paratraqueal inferior derecha de 15 mm en, sin cambios significativos de tamaño. Hernia hiatal por deslizamiento, con fondo parte del cuerpo gástrico ascendido al tórax. Sin lesiones óseas de carácter destructivo.

Impresión:
Resolución de la focos de relleno alveolar izquierdos. Aumento de tamaño de nódulo pulmonar del lóbulo superior derecho y aparición de un pequeño nódulo en el lóbulo inferior derecho. Signos inflamatorios de la vía aérea pequeña, bronquiectasias y bronquiolitis constrictiva. Adenopatía paratraqueal inferior derecha, sin cambios. Hernia hiatal.